TC de tórax
Hallazgos: Vía aérea central permeable. No se observa linfonodos mediastínicos aumentados de tamaño. Aorta torácica discretamente dilatada, de trayecto tortuoso, sin cambios. Corazón de tamaño normal. Pericardio fino. Enfermedad intersticial periferica con discretos signos de fibrosis y algunas imágenes aisladas de osificación dendriforme, sin cambios significativos. No han aparecido nódulos pulmonares sospechosos. Tráquea y bronquios principales permeables. No se observa linfonodos mediastínicos aumentado de tamaño. Leve enfisema paraseptal. Dilatación de la aorta ascendente y arco, sin cambios.
Impresión diagnóstica: Control CA vesícula sin evidencia de diseminación intratorácica. Enfermedad pulmonar intersticial estable Enfisema leve.